Tomografía computada de tórax

Descripción de hallazgos:
Examen técnicamente adecuado, con buena opacificación de la arteria pulmonar y sus ramas. No se observan defectos de llene en el árbol arterial pulmonar compatibles con trombos. Tronco de la arteria pulmonar de 32 mm de diámetro. Contenido hipodenso en vena subclavia derecha. Resto de los grandes vasos mediastínicos sin alteraciones. Ateromatosis cálcica aórtica y de la arteria subclavia izquierda. Cardiomegalia, con relación VD/VI < 1. Prótesis valvular mitral y aórtica. Pericardio sin alteraciones. No se observa linfonodos mediastínicos aumentados de tamaño. Tráquea permeable. Secreciones que obliteran parcialmente el bronquio fuente izquierdo. Atelectasia de la língula y parcial de lóbulo inferior izquierdo. Atelectasia subsegmentaria basal derecha. Opacidades lineales mal definidas en la periferia del segmento anterior del LSD. Derrame pleural leve izquierdo. Esqueleto torácico sin lesiones traumáticas ni infiltrativas evidentes. Alambres de esternotomía contínuos. Electrodos epicárdicos.

Impresión:
Examen sin evidencias de tromboembolismo pulmonar. Dilatación del tronco de la arteria pulmonar. Obliteración parcial del bronquio fuente izquierdo. Atelectasia de la língula y parcial de lóbulo inferior izquierdo. Atelectasia subsegmentaria basal derecha. Trombosis de la vena subclavia derecha. Ateromatosis cálcica aórtica y de la arteria subclavia izquierda. Cardiomegalia. Derrame pleural leve izquierdo.